Tomografía computada de tórax
Descripción de hallazgos: Se obtuvo moderado contraste en la arteria pulmonar y sus ramas. No se observa defecto sugerente de tromboembolismo. Aorta torácica de calibre normal, con calcificación parietal. Traquea y bronquios principales permeables. Bronquiectasias cilíndricas bilaterales de predominio al lóbulo inferior. Abundantes opacidades centro-lobulillares en árbol en brote. Extensas áreas de disminución de la densidad y de la vascularización parchados en ambos campos pulmonares. Banda parenquimatosa de aspecto atelectásico bibasal. No observo derrame pleural. Moderado derrame pericárdico. Adenopatías paracardiacas anteriores. No observo adenopatías mediastínicas hiliares ni supraclaviculares.
Impresión: Sin evidencias de tromboembolismo pulmonar. Extensa alteración difusa de la vía aérea con patrón mixto con áreas de atrapamiento aéreo, mosaico de perfusión y bronquitis infecciosa.